TOMOGRAFÍA COMPUTADA DE TÓRAX

HALLAZGOS:
Árbol traqueo-bronquial principal permeable. Nódulo sólido subpleural en el segmento apical el LSD de 8 mm (imagen 34). Nódulo en vidrio esmerilado de 4 mm en el segmento anterior del LSD (imagen 72). No se observan imágenes de condensación. Banda densa de aspecto residual en el lóbulo medio. Superficies pleurales y pericardio sin alteraciones. Corazón de tamaño normal. Grandes vasos mediastínicos de trayecto y calibre normales. Ateromatosis aórtica con placas hipodensas, de bordes irregulares. Reservorio de quimioterapia en el plano subcutáneo de la región infraclavicular derecha, con catéter con extremo distal en vena cava superior. No se observan linfonodos mediastínicos aumentados de tamaño. Esqueleto torácico sin lesiones traumáticas ni infiltrativas evidentes.

IMPRESIÓN:
Nódulos pulmonares en el LSD, de aspecto indeterminado, estables en tamaño. Ateromatosis aórtica